TC DE TÓRAX

HALLAZGOS:
Árbol tráqueo bronquial principal permeable. Bandas atelectásicas subsegmentarias lineales bilaterales, mayores en ambos lóbulos inferiores. No se observan imágenes de condensación ni nódulos sospechosos. Superficies pleurales y pericárdica sin alteraciones. Corazón de tamaño conservado. Grandes vasos mediastínicos de calibre y trayecto conservado. Arteria pulmonar mide 25 mm. Linfonodos mediastínicos de tamaño conservado. Pequeña lesión lítica de aspecto no agresivo con morfología enrejado en el cuerpo vertebral de T2, sugerente de un hemangioma. No se observan lesiones traumáticas ni sustitutivas del esqueleto torácico.

IMPRESIÓN:
Atelectasias subsegmentarias bilaterales. Pequeño hemangioma en el cuerpo vertebral de T2.